TC de tórax

Descripción de hallazgos:
Árbol traqueobronquial principal permeable. Se ha retirado el tubo traqueal. Se mantiene el leve engrosamiento bronquial difuso. Regresión del foco de condensación del lóbulo inferior derecho, actualmente con opacidades en vidrio esmerilado de distribución preferentemente peribronquiales. Las otras opacidades de relleno alveolar en los segmentos basales del lóbulo inferior izquierdo, son de menor magnitud. Cambios postquirúrgicos en el lóbulo superior izquierdo. Estabilidad en el tamaño de los pequeños nódulos del segmento lateral del lóbulo medio (203) y del segmento basal lateral del lóbulo inferior izquierdo (295). Calcificaciones vasculares en el lóbulo inferior izquierdo. Superficies pleurales y pericardio sin alteraciones. Grandes vasos mediastínicos de calibre normal. Corazón de tamaño normal. No se identifican linfonodos mediastínicos aumentados de tamaño. Sonda enteral con extremo distal infradiafragmático. Esqueleto torácico sin lesiones agresivas. Catéter central de inserción periférica derecho con extremo en vena subclavia derecha. Trayecto de catéter de derivación subcutáneo en el hemitórax derecho.

Impresión diagnóstica:
Regresión del foco de condensación y disminución de las opacidades de relleno alveolar en el lóbulo inferior izquierdo. Resto del estudio sin cambios significativos que consignar.